Antecedentes clínicos: Neoplasia de colon descendente. Etapificación.
Descripción de hallazgos: Tráquea y bronquios permeables. No se observan focos de condensación. Nódulo de 4 mm en el lóbulo medio (imagen 186). Nódulo de 5 mm en el lóbulo inferior derecho (imagen 181). Nódulo de 3 mm basal izquierdo (imagen 278). Nódulo 3 mm del lóbulo superior izquierdo (imagen 161). No se observa engrosamiento o derrame pleural. Aorta torácica y arteria pulmonar de calibre conservado. Corazón de tamaño normal. No se observan adenopatías hiliares o mediastínicas. Estructura ósea sin lesiones destructivas o infiltrativas.
Impresión: Pequeños nódulos pulmonares inespecíficos.